Informe de TC de tórax
Hallazgos: Artefacto de movimiento e hipoinsuflación que limitan la interpretación de las imágenes. Examen con adecuada opacificación de la arteria pulmonar y sus ramas. No se observan defectos de llene categóricos tanto en ramas principales como en ramas segmentarias. Extenso derrame pericárdico, de mayor cuantía que el examen anterior, con hojas pericárdicas de grosor normal, sin relace significativo, de baja densidad. Corazón de tamaño aumentado principalmente en cavidades derechas, asociado a una dilatación del tronco de la arteria pulmonar de 40 mm y sus ramas principales, sin cambios significativos al examen anterior. Aorta de calibre conservado, con placas ateromatosas calcificadas parietales. No se observa dilatación de las arterias bronquiales. Adenopatías paratraqueales derechas, retrotraqueales y perihiliares derechas. Árbol tráqueo bronquial principal permeable. Opacidades en vidrio esmerilado bilaterales, asociada a áreas de patrón en mosaico de perfusión, de mayor cuantía que el examen anterior. Atelectasias subsegmentarias del LM, língula y lóbulos inferiores. No se observa derrame pleural. Glándula tiroidea aumentada de tamaño. No se observa lesiones destructivas en el esqueleto torácico.
Impresión diagnóstica: Examen sin evidencia actual para tromboembolismo pulmonar. Derrame pericárdico severo, de mayor cuantía que el examen anterior. Dilatación de la arteria pulmonar y sus ramas, asociado a dilatación de las cavidades cardiacas derechas y patrón en mosaico de perfusión que sugiere la presencia de hipertensión pulmonar y sobrecarga ventricular derecha. Adenopatías mediastínicas sin cambios significativos. Adenopatía perihiliar derecha, inespecífica.